Descripción de hallazgos:
Raiz aortica, unión sinotubular, aorta ascendente y cayado aórtico de calibre y trayecto conservado. Aorta ascendente mide 2.7 cm de diámetro.El cayado mide 2.5. Calcificaciones de la adventicia en la aorta descendente. Flap de disección que parte aproximadamente 2 cm bajo el origen de la subclavia izquierda, de aspecto crónico, con un lumen parcialmente trombosado en su origen, que alcanza su diámetro máximo en la aorta descendente a la altura de la décima arteria intercostal alcanzando los 38 mm A este nivel el lumen falso alcanza un diámetro máximo de 24 mm y existe un sitio de comunicación interlumenes de 4 mm, similar al estudio previo. El otro sitio de mayor diámetro es a la altura del bronquio fuente izquierdo alcanzando los 37 mm, también sin cambio significativo (antes medía 36 mm) . Pequeña comunicación entre el lumen verdadero y el falso de 3 mm en la aorta descendente, a la altura de la séptima arteria intercostal izquierda. No se observa flap de disección en los troncos supraaorticos Como variante anatómica se observa origen común del tronco braquiocefálico derecho y la arteria carótida común izquierda. Arteria pulmonar de calibre y trayecto conservado. Árbol traqueo bronquial principal permeable. Parénquima pulmonar de densidad conservada. No se observan focos de condensación ni masas. No se observan adenopatías mediastínicas. No se observa derrame pleural ni neumotórax. Cámaras cardíacas de tamaño dentro de límites normales. No se observa derrame pericárdico.

Impresión:
Control de disección aortica tipo B con lumen falso parcialmente trombosado, sin variaciones significativas al comparar con examen del año 2008